HALLAZGOS: Árbol traqueobronquial principal permeable. Parénquima pulmonar sin imágenes de condensación ni nódulos sospechosos. Algunas atelectasias de aspecto secuelar lóbulo inferior derecho asociado a bronquiectasias por tracción. La región apical izquierda se identifica tracción del bronquio para el lóbulo superior, identificándose el parénquima pulmonar de este lóbulo reemplazado por quistes. Pericardio sin alteraciones. Corazón de tamaño normal. Aumento de diámetro del tronco de la arteria pulmonar, mide 24 mm. Prótesis aórtica que se origina posterior al nacimiento de los vasos supraaórticos y alcanzan su porción distal la porción tóraco-lumbar. Adenopatía paratraqueal inferior derecha de 15 mm. Gran hernia hiatal con ascenso completo del estómago, el que se identifica mal rotado. En la porción abdominal identifica un segundo stent que impresionan ubicarse en la emergencia de la arteria renal izquierdo. Esqueleto torácico sin lesiones. Importante escoliosis dorsolumbar de convexidad izquierda. Espondilosis dorsal.
IMPRESIÓN: Rotoescoliosis dorsolumbar. Prótesis aórtica. Aumento del diámetro del tronco la arteria pulmonar. Banda cicatricial, bronquiectasias por tracción y quistes aéreos de aspecto secuelar. Considerar secundario a tuberculosis.